TC DE TÓRAX
HALLAZGOS: Vía aérea principal permeable. No se observa focos de condensación. Persisten algunos nódulos pulmonares bilaterales de hasta 4 mm sin cambios. Fenómenos atelectásicos en língula y lóbulo medio. No se observa derrame pleural ni neumotórax. Disminución de calibre de la vena braquiocefálica izquierda. Aorta torácica y tronco de la arteria pulmonar de calibre normal. Corazón de tamaño normal. Disminución de tamaño de las adenopatías mediastínicas previamente descritas, a modo de ejemplo los linfonodos prevasculares que previamente medían hasta 13 mm actualmente miden hasta 7 mm; los linfonodos paraesofágicos y retrocrurales también han disminuido significativamente de tamaño, actualmente el mayor mide aproximadamente 9 mm y previamente medía 13 mm. Persiste leve aumento de tamaño del ventrículo derecho.
IMPRESIÓN: Pequeños nódulos pulmonares bilaterales estables en tamaño. Disminución de tamaño de las adenopatías mediastínicas previamente descritas.